TC de tórax
Hallazgos: Tubo traqueal bien situado. Secreciones traqueales. Cambios cicatriciales y granulomas apicales bilaterales. Áreas de disminución de atenuación en el parénquima pulmonar, con aspecto de obstrucción de la vía aérea distal. Leve derrame pleural bilateral simétrico. Atelectasia basal posterior, asociado al derrame. Grandes vasos del mediastínicos de trayecto y calibre conservado. Vía venosa con extremo en vena cava superior. Ateroesclerosis aórtica. Corazón de tamaño normal. Linfonodos hiliares y mediastínicos normales. Leve cantidad de líquido paracardìaco, aparentemente en relación a una pequeña hernia de Morgagni. Fracturas costales derechas, consolidadas. Aplastamiento de cuerpos vertebrales dorsales que compromete T5, T7 y T12. Tiroides de estructura heterogénea.
Impresión: Cambios cicatriciales apicales y obstructivos de la vía aérea distal. Leve derrame pleural bilateral y atelectasia pasiva en los lóbulos inferiores asociado al derrame. Aplastamiento de cuerpos vertebrales. Fracturas costales derechas consolidadas.